Tomografía computada de tórax
Descripción de hallazgos: Vía aérea principal permeable. No se observan focos de condensación ni nódulos sospechosos. Nódulo pericisural poligonal del segmento superior del lóbulo inferior derecho, de 4 mm, con aspecto de linfonodo intrapulmonar. Superficie pleural y pericardio sin alteraciones. Corazón de tamaño normal. Arteria pulmonar de 31 mm. Aorta de calibre normal, con calcificaciones parietales del arco aórtico y en región sinusal. Relación arteria pulmonar /Aorta menor de 1. Esqueleto torácico sin lesiones traumáticas ni destructivas. Cambios degenerativos de la columna dorsal.
Impresión diagnóstica: Estudio sin evidencia de diseminación ni neoplasia primaria en tórax. Ateromatosis aórtica leve.